Hallazgos:
Árbol traqueo-bronquial principal permeable. No han aparecido focos de condensación ni nódulos sospechosos. Persisten las bandas atelectásica de los segmentos basales lateral y posterior y del segmento superior del lóbulo inferior derecho, sin cambios. Resolución del derrame loculado basal lateral del lóbulo inferior derecho, solo persistiendo mínimo derrame laminar derecho. Disminución del realce de las hojas pleurales. Corazón tamaño normal. Pericardio sin alteraciones. Grandes vasos mediastínicos permeables y de calibre conservado.. Mínima ateromatosis aórtica calcificada. Disminución de tamaño de los linfonodos paratraqueal inferior derecho e hiliar derecho, actualmente de tamaño normal. Cambios degenerativos en la columna dorsal. Esqueleto torácico sin lesiones destructivas.

Impresión:
Resolución del bolsillo de derrame pleural loculado y de las adenopatías mediastínicas, persistiendo sólo derrame laminar a derecha. Atelectasias del lóbulo inferior derecho.